Hallazgos: Tráquea y bronquios principales permeables. Pulmones adecuadamente insuflados, sin imágenes de condensación ni nódulos mayores de 5 mm. No se observa derrame pleural ni neumotórax. Tampoco neumomediastino. Corazón de tamaño normal. Pericardio sin alteraciones. Grandes vasos mediastínicos de trayecto y calibre normales. Como variante se aprecia vena hemiácigos accesoria. No se observan linfonodos mediastínicos aumentados de tamaño. Esqueleto torácico sin lesiones. Hernia hiatal. Cuerpo extraño esofagico, ya descrito en otra peticion
Impresión: Examen sin hallazgos significativos.